TC DE TÓRAX

HALLAZGOS:
Tráquea y bronquios permeables, de calibre normal, parénquima pulmonar de estructura conservada, sin focos de condensación ni nódulos sospechosos. Superficies pleurales normales. Grandes vasos de trayecto y calibre conservado. Corazón de tamaño normal. Pericardio sin alteraciones. Timo levemente aumentado de tamaño . Linfonodos hiliares y mediastínicos de tamaño normal.

IMPRESIÓN:
Timo levemente aumentado de tamaño.